TC de tórax
Hallazgos: El nódulo pulmonar izquierdo de 9 mm no presenta cambios de morfología ni tamaño. Pequeño nódulo de 2 mm en el lóbulo superior derecho, también sin cambios. No han aparecido otros nódulos. No se observan focos de condensación. Enfisema pulmonar de predominio centrolobulillar. Superficies pleurales normales. Grandes vasos de trayecto y calibre conservado. Placas de ateroma calcificadas en la pared aórtica y en arterias coronarias. Corazón de tamaño normal. Pericardio sin alteraciones. Linfonodos hiliares y mediastínicos normales.
Impresión: Nódulo pulmonar izquierdo sin variaciones al comparar con estudio previo.